Informe de TC de tórax

Descripción de hallazgos:
Árbol tráqueo-bronquial principal permeable. Atelectasia cicatricial asociada a bronquiectasias, algunas con contenido calcificado del lóbulo superior derecho, condición que no ha variado respecto de examen previos. Hay hiperinsuflación compensatoria, especialmente del lóbulo medio. Persisten múltiples opacidades pulmonares nodulares, centrolobulillares, algunas ramificadas y otras confluyendo en áreas de relleno alveolar que se distribuyen fundamentalmente en el segmento ápico-posterior del lóbulo superior izquierdo, ambos lóbulos inferiores. Respecto de examen previo se ve mayor compromiso pulmonar en segmentos basales del lóbulo inferior izquierdo y basal anterior del lóbulo inferior derecho. No observo áreas de panalización ni lesiones pulmonares cavitadas, no se observa derrame pleural ni pericárdico. Corazón de tamaño normal. Grandes vasos mediastínicos de calibre habitual.

Impresión diagnóstica:
Atelectasia cicatricial del lóbulo superior derecho, hiperinsuflación compensatoria del lóbulo medio. Patrón de compromiso pulmonar difuso, sugerente de compromiso inflamatorio que incluye la vía aérea pequeña, asociado a áreas de relleno alveolar, que han aumentado respecto de control previo disponible.